TC de tórax
Descripción de hallazgos: Arbol traqueo-bronquial principal permeable. Parénquima pulmonar sin imágenes de condensación ni nódulos. Finas opacidades lineales bibasales de aspecto residual. No se observan linfonodos mediastínicos aumentados de tamaño. Corazón de tamaño normal. Pericardio sin alteraciones. Grandes vasos mediastínicos de trayecto y calibre normales. No se observa derrame pleural. No se observa masas en la zona de trayecto esofágico. Esqueleto torácico sin lesiones destructivas. Dilatación de la vía biliar extrahepática. Sonda enteral con extremo distal intraabdominal. Hernia diafragmatica postero medial derecha con contenido adiposo, sin signos de complicación.
Impresión: Examen sin hallazgos patológicos significativos.